Hallazgos: Arbol tráqueo bronquial principal permeable. Tres pequeños nódulos pulmonares : nódulo de 3 mm en el LSD (imagen 27), dos nódulos de 3 mm en el LII (Imagen 57, 80) Imagen aislada de enfisema en el segmento apical del LSD. Corazón de tamaño normal. Grandes vasos mediastínicos de tamaño y trayecto conservado. Linfonodo retrotraqueal de 10 mm Esqueleto óseo sin lesiones destructivas (falta reconstrucción sagital).
Impresión diagnóstica: Pequeños nódulos pulmonares bilaterales de naturaleza indeterminada. Adenopatía retrotraqueal